Informe de TC de tórax

Descripción de hallazgos:
Tráquea y bronquios principales permeables. Pulmones adecuadamente insuflados, sin condensación ni nódulos sospechosos. Pequeño nódulo sólido en el segmento basal anteromedial del lóbulo inferior izquierdo de 4 mm. No hay presencia de derrame pleural ni pericárdico. Grandes vasos mediastínicos de calibre y trayecto conservado. Pequeñas placas ateromatosas calcificadas aórticas en su porción sinusal y aorta descendente. No se observa calcificaciones de la aorta ascendente. Placa calcificada en bifurcación de tronco arterial braquiocefálico derecho. Arteria pulmonar de calibre conservado, mide 25 mm. Corazón de tamaño normal. Extensa ateromatosis calcificada coronaria bilateral. Esqueleto torácico sin lesiones infiltrativas. Disminución difusa en de la densidad hepática, compatible con esteatosis.

Impresión:
Ateromatosis aorto - coronaria.